TOMOGRAFÍA COMPUTADA DE TÓRAX
HALLAZGOS: Tráquea y bronquios permeables, de calibre conservado. Escasas imágenes de enfisema. En el lóbulo superior derecho se observa un nódulo de 2 mm (imagen 55) y en el lóbulo inferior derecho un nódulo de 4 mm (imagen 83). Nódulos triangulares de aspecto benigno en el lóbulo inferior izquierdo. Pequeña opacidad nodular de 3 mm en la língula (imagen 82). No se observan focos de condensación. Superficies pleurales normales. Placas de ateroma en la pared aórtica. Tronco de arteria pulmonar de calibre normal. Corazón de tamaño normal. No se observan adenopatías mediastínicas o hiliares. Estructura ósea sin lesiones.
IMPRESIÓN DIAGNÓSTICA: Pequeños nódulos pulmonares de naturaleza indeterminada.